Descripción de hallazgos: Árbol tráqueo-bronquial principal permeable. Grandes vasos mediastínicos de trayecto y calibre normal. Pulmones bien insuflados, sin imágenes de condensación. Nódulo sólido de 8 mm en segmento anterior del lóbulo superior derecho. Nódulo de 4 mm en segmento basal lateral del lóbulo inferior derecho. No se observa derrame pleural. No se observa linfonodos mediastínicos aumentados de tamaño. Corazón de tamaño normal.
Impresión diagnóstica: No se observan alteraciones en la región hiliar o el mediastino. Nódulos pulmonares derechos de naturaleza indeterminada.